Descripción de hallazgos:
Árbol traqueo-bronquial principal permeable. Parénquima pulmonar sin imágenes de condensación. Mosaico de perfusión asociado a áreas de atrapamiento aéreo en las adquisiciones en espiración de ambas bases pulmonares. Pequeños nódulos en los segmentos apical del LSD, de 4 mm (imagen 43) y superior del LID de 2 mm (imagen 88), Nódulo calcificado de 3 mm en el segmento anterior del LSD, benigno. Corazón de tamaño normal. No se observa derrame pericárdico. Grandes vasos mediastínicos de trayecto y calibre normales No se observan linfonodos mediastínicos aumentados de tamaño. No se observa derrame pleural. Tiroides heterogénea, con algunos nódulos calcificados bilaterales, de hasta 5 mm. Esqueleto torácico sin lesiones óseas destructivas.

Impresión diagnóstica:
Mosaico de perfusión y focos de atrapamiento aéreo bibasales, de aspecto inespecífico. Pequeños nódulos pulmonares derechos de naturaleza indeterminada.